Descripción de hallazgos:
Artefacto por movimiento respiratorio. Vía aérea principal permeable, con algunas secreciones en el lumen de la tráquea. Tubo traqueal a 39 mm. Se ha resuelto la condensación del lóbulo inferior izquierdo, persistiendo atelectasia parcial de ambos lóbulos inferiores. No se observa nódulos sospechosos. Leve engrosamiento septal liso los lóbulos superiores. Derrame pleural laminar bilateral. Vasos del mediastino permeables, sin cambios significativos. No se observa adenopatías mediastínicas. Sonda enteral avanzada a abdomen. Catéter central derecho con extremo distal en vena cava superior. Secuelas de fracturas costales anteriores derechas.

Impresión diagnóstica:
Resolución de la condensación del lóbulo inferior izquierdo. Derrame pleural laminar bilateral. Leve edema intersticial. Resto sin variaciones significativas.